TOMOGRAFÍA COMPUTADA DE TÓRAX
HALLAZGOS: En la raíz aórtica se observa leve calcificación de los velos valvulares. Los diámetros de la raíz aórtica son: Anillo 28 mm. Senos: 37 mm. Unión seno tubular: 24 mm. Aorta ascendente tubular: 30 mm. Arco aórtico de calibre normal con moderada calcificación parietal, sin placas ulceradas. Troncos supraaórticos con secuencia de origen convencional, permeables en su segmento intratorácico. Aorta descendente con moderado ateroma parcialmente calcificado, aunque de calibre normal. Las imágenes de abdomen superior muestran tronco celíaco, arteria mesentérica superior, y ambas arterias renales permeables en segmento visible. Existe engrosamiento parietal e imágenes de cálculos calcificados en interior de la vesícula biliar. No hay alteración de la pleura, ni el pericardio. Linfonodos mediastínicos de menos de 10 mm, no confluentes. Corazón de tamaño normal, calcificación coronaria moderada-severa. Anomalía del origen del tronco coronario izquierdo el cual nace desde el seno derecho muy cercano al origen de la CD, curso prepulmonar. Arteria pulmonar de calibre conservado. Tráquea y bronquios principales permeables, pequeñas imágenes de impactación mucosa bronquial. En el lóbulo superior izquierdo se observa pequeña opacidad nodular de esmerilado de aproximadamente 6 mm (imagen 33) y otra de similares características en imagen 53. Marcapasos en pared torácica superior izquierda, cables por vía subclavia izquierda, electrodos en la orejuela y la región apical del VD sin evidencia de complicación.
IMPRESIÓN: Ateromatosis de la aorta torácica, no complicada. Ateromatosis cálcica de las arterias coronarias. Anomalía del origen del tronco izquierdo sin significación hemodinámica. Vesícula biliar litiásica. Nódulos en vidrio esmerilado del lóbulo superior izquierdo, se sugiere controlar con tomografía computada de baja dosis en 6 a 12 meses.